HALLAZGOS:
Árbol tráqueal permeable. Persiste de similar tamaño masa endobronquial de 32 mm en bronquio del lóbulo inferior izquierdo. Ha disminuido la neumonitis post-obstructiva y existe menor dilatación de estructuras bronquiales. Nódulos basales izquierdos endobronquiales que impresionan corresponder a pequeños broncoceles. Enfisema centrolobulillar en ambos lóbulos superiores, sin cambios. Catéter de quimioterapia izquierdo con extremo distal en vena cava superior. Grandes vasos mediastínicos de trayecto y calibre normal. No se observa derrame pleural ni neumotórax. Linfonodos paracardiacos aumentados de tamaño. Corazón de tamaño normal. Leve derrame pericárdico.

IMPRESIÓN DIAGNÓSTICA:
Masa neoplásica endobronquial del lóbulo inferior izquierdo de discreto menor tamaño, con disminución de fenómenos post-obstructivos. Enfisema pulmonar, sin cambios.